Informe de TC de tórax
Hallazgos: Vía aérea principal permeable, con engrosamiento difuso de las paredes bronquiales. No se observa focos de condensación ni nódulos pulmonares mayores de 5 mm. Bandas parenquimatosas retractiles y nódulos calcificados en las regiones apicales de ambos pulmones, de aspecto secuelar. No se observa derrame pleural. Superficie pleural lisa. Grandes vasos mediastínicos permeables y de calibre conservado. Placas de ateroma parcialmente calcificadas parietales aórticas. Corazón con aumento de tamaño de las aurículas, especialmente a izquierda, no se observa derrame pericárdico. No se observa adenopatías mediastínicas. Persisten algunos linfonodos hiliares de hasta 10 mm, sin cambios. Linfonodo hiliar derecho calcificado. No se observa lesiones agresivas en el esqueleto torácico.
Impresión: Pequeñas adenopatías hiliares, estables. Dilatación de aurícula izquierda. Ateromatosis aórtica.